TC de tórax
Hallazgos: Tráquea y bronquios principales permeables. Engrosamiento bronquial difuso. Nódulo pulmonar 27 x 20 mm de sus diámetros axiales mayores, de bordes espiculados, ubicado en situación paramediastínica en relación al segmento anterior del lóbulo superior izquierdo. La lesión descrita presenta similar tamaño con respecto estudio previo, agregando imágenes de broncograma aéreo. Impresiona amputar una rama de la vena pulmonar superior izquierda. Asocia leve engrosamiento de los bronquios y septos adyacentes a la lesión. Han aparecido algunos nódulos pulmonares sólidos bilaterales, los de mayor tamaño de hasta 8 mm en língula (imagen 125), segmento superior del lóbulo inferior izquierdo (imagen 141) y en el lóbulo inferior derecho (imagen 216). Retículo subpleural de predominio en lóbulos inferiores, asociado a leve opacidad en vidrio esmerilado y algunas bronquiolectasias por tracción de similar distribución, sin cambios. Leve enfisema pulmonar centrolobulillar y paraseptal de predominio en lóbulos superiores. Pericardio sin alteraciones. No se observa derrame pleural. Grandes vasos mediastínicos de calibre y trayecto conservados. Placas ateromatosas hipodensas en aorta y vasos supraaórticos. Corazón de tamaño normal. Numerosas adenopatías cervicales inferiores, paratraqueales superiores derechas, paratraqueales inferiores bilaterales, prevasculares, paraaórticas, subaórticas y subcarinales de hasta 14 mm, las cuales en su mayoría presentan leve aumento de tamaño. Adenopatías hiliares bilaterales, con una adenopatía hiliar derecha significativo mayor tamaño y que mide de hasta 19 mm En esqueleto torácico se identifican numerosas lesión líticas con componente de partes blandas, a modo de ejemplo las de mayor tamaño se observan en la 6ª y 8ª costilla derechas, escápula izquierda, manubrio esternal y en vértebras T3, T7, T8, T11, sin cambios significativos. Reservorio de quimioterapia en la región pectoral izquierda, con extremo distal del catéter en vena cava superior. En los segmentos visibles del abdomen se identifican las numerosas lesiones hepáticas conocidas. Nódulo suprarrenal derecho y engrosamiento nodular suprarrenal izquierdo de naturaleza indeterminada.
Impresión: Nódulo pulmonar del lóbulo superior izquierdo sugerente de neoplasia broncogénica Han aparecido numerosos nódulos pulmonares bilaterales sospechosos de metástasis. Numerosas adenopatías mediastínicas e hiliares bilaterales que impresionan de mayor tamaño. Lesiones osteolíticas en esqueleto torácico axial y periférico compatibles con implantes secundarios. Leve enfisema pulmonar asociado a fibrosis cortical. Ateromatosis aórtica. y de vasos supraaórticos